Informe de TC de tórax

Hallazgos:
Vía aérea principal permeable. No se observa imágenes de condensación. No se observa derrame pleural ni neumotórax. Grandes vasos mediastínicos de calibre normal. Como variante, la arteria vertebral izquierda nace del arco aórtico. Cámaras cardiacas de tamaño normal. Calcificaciones en arterias coronarias. No se observa linfonodos mediastínicos ni hiliares mayores de 10 mm.

Impresión diagnóstica:
Ateromatosis cálcica de arterias coronarias.